Tomografía computada de tórax

Hallazgos:
Adecuado contraste de arteria pulmonar y ramas principales. No se observa defectos de llene sugerentes de trombos. Tronco de la arteria pulmonar de calibre conservado, mide 26 mm. Cámaras cardíacas de tamaño normal, con una relación VD-VI menor de uno. Calcificaciones en arterias coronarias. Aorta torácica de calibre normal. Linfonodos mediastínicos menores de 10 mm. Derrame pleural izquierdo leve. Vía aérea principal permeable, con algunas secreciones en el lumen de la tráquea. Bronquiectasias cilíndricas en el lóbulo superior derecho, segmento anterior del lóbulo superior izquierdo y lóbulos inferiores, con algunos fenómenos de impactación mucosa en la vía aérea distal. Atelectasias bibasales, mayor a izquierda. Algunos nódulos y opacidades nodulares en el segmento anterior del lóbulo superior, peribroncovasculares, el mayor de 13 mm (imagen 162). Esqueleto torácico sin lesiones destructivas.

Impresión:
Examen sin evidencias de tromboembolía pulmonar. Bronquiectasias bilaterales. Nódulos pulmonares izquierdos que pueden ser de origen inflamatorio. Leve derrame pleural izquierdo.